HALLAZGOS: Examen técnicamente adecuado, con buena opacificación de la arteria pulmonar y sus ramas. No se observan defectos de llene en el árbol arterial pulmonar compatibles con trombos. Tronco de la arteria pulmonar de 27 mm de diámetro. Cámaras cardiacas de tamaño conservado, con relación VD/VI < 1. Grandes vasos mediastínicos sin alteraciones. Atermatosis cálcica en el tronco braquicefálico. No se observan linfonodos mediastínicos aumentados de tamaño. Superficies pleurales y pericardio sin alteraciones. Árbol traqueo-bronquial principal permeable. Pulmones adecuadamente insuflados, sin imágenes de condensación ni nódulos. Escaso engrosamiento septal y retículo en el aspecto posterior de ambas bases pulmonares, inespecífico. Atelectasia subsegmentaria basal derecha. Esqueleto torácico sin lesiones traumáticas ni infiltrativas evidentes. Incidenalmente se observan numerosos cálculos calcificados de hasta 4 mm en la vesícula biliar.
IMPRESIÓN: Examen sin evidencias de tromboembolismo pulmonar. Colelitiasis.